Informe de TC de tórax
Hallazgos: Traquea y bronquios fuentes de trayecto y calibre conservado, permeables No se identifican linfonodos mediastínicos mayores de 10 mm. Pequeños linfonodos calcificados hiliares derechos. Corazón de tamaño normal. Aorta torácica de calibre conservado con pequeñas placas ateromatosas calcificadas en el cayado y raíz aórtica. No hay signos de derrame pericárdico. El nódulo pulmonar calcificado del lóbulo inferior derecho, y la calcificación pleural a la altura de la aurícula izquierda, no demuestran cambios Los nódulos pulmonares de los segmento basal lateral de lóbulo inferior derecho y lateral del medio, de 6 y 2 mm de diámetro, respectivamente, no demuestran cambios. Banda lineal de aspecto cicatricial en base pulmonar derecha, sin cambios, Quistes hepáticos simples en cortes tomográficos bajos, sin variaciones significativas con respecto a control previo.
Impresión: . Control de nódulos pulmonares, sin cambios significativos respecto a estudio previo